Tomografía computada de tórax
Descripción de hallazgos: Tráquea y bronquios principales permeables. Dilatación bronquial cilíndrica y varicosa en todos los lóbulos, más destacado en los lóbulos inferiores. Focos de vidrio esmerilado focal de distribución centrolobulillar en lóbulo superior derecho, segmentos posteriores de lóbulos inferiores y língula. No se observan focos de condensación ni nódulos pulmonares mayores de 3 mm. No se observa derrame pleural. Grandes vasos de trayecto normal. La aorta ascendente mide 29 mm y la aorta descendente 21 mm. El tronco de la arteria pulmonar mide 29 mm. Placas de ateroma calcificadas en aorta y arterias coronarias. Corazón de tamaño normal. Pericardio sin alteraciones. Linfonodos mediastínicos, hiliares y parietales normales. Dilatación esofágica. Catéter de diálisis en vena cava inferior.
Impresión: Bronquiectasias bilaterales. Opacidades en vidrio esmerilado focal bilateral con aspecto de compromiso infeccioso.